Descripción de hallazgos: Árbol traqueo bronquial principal permeable. No se observan focos de condensación ni nódulos pulmonares de aspecto sospechoso. Enfermedad pulmonar difusa caracterizada por opacidades en vidrio esmerilado de predominio basal y periférico, con aisladas bronquiolectasias por tracción, sin panalización, también hay algunos parches de vidrio esmerilado en los lóbulos superiores y discreto engrosamiento septal en el lóbulo superior derecho. Material de sutura periférico en el pulmón derecho. No se observa derrame pleural ni pericárdico. Corazón de tamaño normal. Grandes vasos mediastínicos de trayecto y calibre normal. Tronco de la arteria pulmonar de 26 mm. Algunas pequeñas calcificaciones en relación al ligamento arterioso. Algunos linfonodos paratraqueales derechos de hasta 8 mm. No se identifican lesiones óseas traumáticas o destructivas del esqueleto torácico. Osteocondrosis multisegmentaria. Disminución difusa de densidad hepática, compatible con esteatosis.
Impresión diagnóstica: Enfermedad pulmonar difusa no fibrosante, con predominio de vidrio esmerilado. Los diagnósticos diferenciales principales son NSIP y neumonitis por hipersensibilidad.